Tomografía computada de tórax
Descripción de hallazgos: Tráquea y bronquios principales permeables, con escasas secreciones. Engrosamiento difuso de las paredes bronquiales. Engrosamiento de septos interlobulillares más evidente la mitad superior de ambos pulmones, de contorno liso y bien definido. Algunos focos en vidrio esmerilado centrolobulilalres del segmento posterior de LSD y del segmento apical de LID. Retículo periférico inespecífico. El derrame pleural bilateral leve a moderado, mayor derecha asocia a atelectasia pasiva los lóbulos inferiores. No se observan nódulos pulmonares sospechosos. Corazón aumentado de tamaño. Calcificaciones en el anillo la válvula mitral Pericardio sin alteraciones. Extensas calcificaciones de arterias coronarias, aorta y troncos supraaórticos. Aumento del diámetro del tronco de la arteria pulmonar, mide hasta 38 mm. Adenopatía paraaortica de 12 mm en su eje menor. No se identifican otras adenopatías según criterio de tamaño. No se aprecia lesiones óseas traumáticas ni destructivas. Cambios degenerativos de la columna vertebral. Alambres de esternotomía en línea media, continuos.
Impresión diagnóstica: Signos de edema pulmonar intersticial. Derrame pleural bilateral mayor derecha y atelectasia pasiva de los lóbulos inferiores. Cardiomegalia. Aumento del diámetro de la arteria pulmonar. Aterosclerosis aórtica y coronaria.